TOMOGRAFÍA COMPUTADA DE TÓRAX

DESCRIPCIÓN DE HALLAZGOS:
Árbol traqueo-bronquial principal permeable. No se observa focos de condensación ni nódulos sospechosos. No se observa derrame pleural. Superficies pleurales y pericárdica sin alteraciones. Corazón de tamaño normal. Grandes vasos mediastínicos de trayecto y calibre conservados. No se observan adenopatías mediastínicas. No se observan lesiones óseas traumáticas ni destructivas.

IMPRESIÓN DIAGNÓSTICA:
Examen sin hallazgos de significado patológico.